Tomografía computada de tórax

Hallazgos:
Árbol traqueo-bronquial principal permeable. Pulmones adecuadamente insuflados, sin imágenes de condensación ni nódulos sospechosos. Bandas atelectásicas bibasales A nivel del tercio proximal del esófago se observa un cuerpo extraño hiperdenso de morfología rectangular plana que mide 14 x 23 mm. No se observan aire extraluminal ni colecciones asociadas. No se observan derrame pleural Corazón de tamaño normal. Grandes vasos mediastínicos de trayecto y calibre normales. No se observan linfonodos mediastínicos aumentados de tamaño.

Impresión:
Cuerpo extraño esofágico alto, probablemente vidrio, sin signos de perforación.